Informe de TC de tórax
Hallazgos: Árbol tráqueo-bronquial principal permeable. Grandes vasos mediastínicos de trayecto y calibre normal. Pulmones bien insuflados, con imágenes de condensación multifocales bilaterales que comprenden todos los lóbulos pulmonares. No se observa derrame pleural. Linfonodos mediastínicos y cervicales aumentados en número, de tamaño. Corazón de tamaño normal.
Impresión: Condensación multifocal bilateral. Aumento del número de linfonodos mediastínicos y cervicales.